TC de tórax

Hallazgos:
Se obtuvo buena representación del corazón con técnica gatillada, si bien hay artefactos debido a ritmo irregular durante el estudio. Hallazgos: Prótesis mecánica de doble disco en posición mitral con diámetro interno 20 mm y externo 25 mm, no se muestra engrosamientos patológicos en torno a la prótesis ni calcificaciones. La movilidad de los velos impresiona conservada, presentan ángulo de apertura de 80-82° , y ángulo de cierre de 19-23°. Corazón aumentado de tamaño, moderada dilatación de cavidades derechas y dilatación severa de aurícula izquierda. No se demostró trombos cavitarios. Arteria pulmonar y sus ramas permeables. Aorta torácica de calibre normal. Troncos supraaórticos con secuencia de origen convencional, permeables. Válvula aórtica de tres velos finos no calcificados.

Impresión:
Cardiomegalia, dilatación de aurícula izquierda.